Tomografía computada de tórax

Hallazgos:
Aorta torácica de calibre y trayecto conservado en todos sus segmentos. No se identifica signos de disección, hematomas ni aneurismas. Leve ateromatosis cálcica del cayado. Tronco celíaco, arteria mesentérica superior e inferior y arterias renales permeables. Arterias subclavia y axilar izquierdas permeables, sin evidencias de estenosis significativa ante las maniobras dinámicas. Tronco de la arteria pulmonar mide 24 mm de diámetro. Corazón de tamaño normal. Linfonodos mediastínicos de tamaño habitual. Superficies pleurales y pericardio sin alteraciones. No se observa focos de condensación. Pequeño nódulo de 3 mm en el segmento lateral basal del lóbulo inferior derecho. No se observa nódulos sospechosos. Esqueleto torácico sin lesiones infiltrativas. Pequeña hernia hiatal por deslizamiento. Lesión focal hepática de aspecto quístico de 13 mm en el segmento IV a.

Impresión:
Ateromatosis aórtica. Pequeña hernia hiatal. Quiste hepático.